Tomografía computada de tórax

Hallazgos:
Se logra adecuado contraste a nivel de arteria pulmonar y ramas segmentarias. Defecto de llene central en rama de la arteria pulmonar para el segmento anterior del LSD, con extensión a ramas subsegmentarias. Arteria pulmonar a nivel de la bifurcación de calibre normal. Cámaras cardiacas de tamaño normal, sin desviación de septo y con relación VD/VI menor a 1. Árbol tráqueo-bronquial principal permeable. Grandes vasos mediastínicos de trayecto y calibre normal. Numerosas imágenes cistoideas bilaterales, la mayor de 9mm en segmento anterior del LSI. No se observan imágenes de condensación pulmonar ni nódulos sospechosos. No se observa derrame pleural. Adenopatía mediastínica 11mm paratraqueal inferior izquierda (img 47). Linfonodo hiliar derecho calcificado. Reservorio de QT en hemitórax izquierdo, con extremo distal del catéter en VCS. No se observan lesiones óseas destructivas en esqueleto toráxico.

Impresión diagnóstica:
Tromboembolismo pulmonar agudo segmentario del LSD. Imágenes cistoideas pulmonares, con aspecto de leve enfisema. Adenopatía mediastínica aislada, indeterminada.